Informe de TC de tórax

Descripción de hallazgos:
Artefacto de movimiento respiratorio que limita evaluación. Vía aérea central permeable. Tubo traqueal a 58 mm de la carina. Engrosamiento septal liso pulmonar bilateral, de aspecto congestivo. Persisten las opacidades nodulares periféricas y de relleno peribroncovasculares mal definidos, de predominio superior. Ha reaparecido el derrame pleural a derecha, actualmente de leve cuantía y sin signos de loculación. Disminución del derrame pleural izquierdo loculado, con drenaje multipropósito en la región posterolateral basal, actualmente leve. Asocia engrosamiento difuso y realce de las hojas pleurales, sin áreas nodulares. El lóculo basal posterior tiene un espesor de 2,4 cm (antes 5,5 cm). El otro lóculo más pequeño localizado hacia la pleura mediastínica superior, no presenta cambios significativos. Persiste la atelectasia del lóbulo inferior izquierdo y se ha agregado atelectasia parcial del lóbulo inferior derecho. Grandes vasos mediastínicos permeables, sin cambios. Dilatación de cavidades cardíacas izquierdas, sin derrame pericárdico. Persisten las adenopatías subaórticas, paraaórticas y prevasculares así como las pequeñas adenopatías en cadenas mamarias internas. Catéter venosos derecho e izquierdo con extremos distales en cava superior, sin cambios. Sonda enteral avanzada a abdomen. Esqueleto torácico sin lesiones agresivas.

Impresión:
Leve derrame pleural izquierdo loculado, que ha disminuido. Recidiva del derrame pleural derecho, actualmente leve, sin signos de loculación. Atelectasia del lóbulo inferior izquierdo. Persistencia de los focos de relleno alveolar y opacidades nodulares de posible origen inflamatorio infeccioso. Signos de edema pulmonar. Resto del estudio sin nuevos hallazgos.